Informe de TC de tórax
Antecedentes: Post paro cardiorrespiratorio.
Hallazgos: Vía aérea principal permeable, con secreciones en bronquio fuente izquierdo. Tubo traqueal a 58 mm de la carina. Extensos focos de condensación en los lóbulos inferiores y segmento posterior del lóbulo superior derecho. Algunas opacidades en vidrio esmerilado en el segmento apicoposterior de lóbulo superior izquierdo. No se observa nódulos sospechosos ni derrame pleural significativo. No se observa neumotórax. Grandes vasos mediastínicos de calibre conservado. Corazón de tamaño normal, no se observa derrame pericárdico. No se identifica adenopatías. Catéter yugular derecho con extremo distal en vena cava superior. No se identifica lesiones óseas destructivas traumáticas.
Impresión: Extensos focos de condensación bilaterales.